HALLAZGOS: Árbol traqueo bronquial principal permeable. Pequeñas bandas atelectásicas en ambas basas pulmonares Resolución prácticamente completa de las opacidades en vidrio esmerilado focos de condensación en estudio previo, persisten finas bandas parenquimatosas lineales y arciformes, y retículo subpleural, de aspecto residual. Se asocian a dilataciones bronquiales de predominio lóbulos inferiores. Escaso enfisema paraseptal en lóbulos superiores. Dilatación de la arteria pulmonar de 33 mm, de similar calibre. Resto de los grandes vasos mediastínicos de trayecto y calibre normales. Origen en cayado aórtico de arteria vertebral izquierda como variante. Placas de ateroma cálcicas parietales aórticas Corazón de tamaño normal. Calcificaciones coronarias. Superficies pleurales y pericardio sin alteraciones. No se observan linfonodos mediastínicos aumentados de tamaño. Disminución de la densidad hepática. Calcificaciones pequeñas en el lumen de la vesícula biliar parcialmente visualizadas. Leve esplenomegalia sin cambios. Cambios degenerativos de la columna vertebral, con mayor afectación en segmentos cervicales. No se observan lesiones óseas de aspecto agresivo.
IMPRESIÓN DIAGNÓSTICA: Resolución de la neumonía viral multifocal, persistiendo algunas opacidades bilaterales de aspecto residual. Colecistolitiasis. Resto del estudio sin cambios significativos consignar.